TC de tórax
Hallazgos: Árbol traqueo-bronquial principal permeable. Han aumentado de tamaño los nódulos visualizados en estudio previo (imágenes 94, 117, 153, 157, 240). Destacan tres opacidades nodulares subpleurales más definidas y de mayor tamaño, una en el segmento basal posterior del lóbulo inferior derecho (imagen 243) mide 8 mm y medía 6 mm, y dos en el lóbulo inferior izquierdo (imágenes 196 y 228). Opacidad nodular de 3 mm en el segmento anterior del lóbulo superior derecho (imagen 141) y otra de 2 mm en el segmento apicoposterior del lóbulo superior izquierdo (imagen 121), Nódulo cisural de 2 mm en el segmento superior del lóbulo inferior izquierdo (imagen 144) no presente en examen previo. Nódulo con centro de menor densidad de 6 mm en el segmento basal posterior del lóbulo inferior izquierdo (imagen 248). Media 3 mm en el estudio anterior. Fina banda atelectásica en el segmento basal posterior del lóbulo inferior izquierdo Pericardio sin alteraciones. Corazón de tamaño normal. Grandes vasos mediastinicos de calibre y trayectos normales. No se observan linfonodos mediastinicos aumentados de tamaño. Esqueleto torácico sin lesiones traumáticas ni infiltrativas evidentes. Reservorio de quimioterapia en región pectoral superior izquierda, con extremo distal del catéter en vena cava superior.
Impresión diagnóstica: Control de nódulos pulmonares compatible con metástasis, de mayor tamaño respecto a examen de 02/06/17